Informe de TC de tórax

Hallazgos:
Árbol tráqueo-bronquial principal permeable. Aorta de trayecto y calibre normal. Enfisema centrolobulillar y paraseptal. Nodulo subsolido de 12 mm en el segmento medial del lóbulo medio (imagen 122). Nodulo subsolido de 8 mm de diámetro en el lóbulo superior derecho (imagen 61). Nódulo subsolido de 6 mm en el segmento superior del lóbulo inferior derecho (imagen 118). Nódulo sólido de 7 mm en el segmento anterior del lóbulo superior derecho (imagen 111). No se observa derrame pleural. No se observa linfonodos mediastínicos aumentados de tamaño. Corazón de tamaño normal.

Impresión diagnóstica:
Sin evidencia de aneurisma aortico intratoracico. Nódulos pulmonares de naturaleza indeterminada. Se sugiere controlar en tres meses (particularmente el nódulo subsólido de 12 mm que en caso de persistir corresponde a lesión sospechosa).